Tomografía computada de tórax
Descripción de hallazgos: Tráquea y bronquios permeables, de calibre normal. Condensación en segmentos basales posteriores y laterales de ambos lóbulos inferiores, asociado a leve derrame pleural, mayor a izquierda. No se observan otros focos de condensación. No se visualizan signos de cavitación. Grandes vasos de trayecto y calibre conservado. Corazón de tamaño normal. Linfonodos hiliares y mediastínicos normales.
Impresión: Hallazgos compatibles con neumonia basal bilateral. Leve derrame pleural.